Descripción de hallazgos: Árbol traqueo-bronquial principal permeable. Pulmones sin imágenes de condensación ni nódulos sospechosos. Cisura accesoria inferior derecha. Superficies pleurales y pericardio sin alteraciones. Corazón de tamaño normal. Grandes vasos mediastínicos de trayecto y calibre normales. No se observa linfonodos mediastínicos aumentados de tamaño. Esqueleto torácico sin lesiones infiltrativas evidentes. Discreta irregularidad de la cortical del arco anterior de la 6ta costilla derecha, sugerente de fractura no desplazada. También se identifica resaltes de la cortical de los arcos costales anteriores de la 3ra y 5ta costillas, adyacentes a la articulación costocondral derecha. No se observa alteraciones de las partes blandas adyacentes. Leve aumento de tamaño del lóbulo tiroideo izquierdo, con un nódulo de 14 mm, con una pequeña calcificación en su espesor. Pequeña hernia diafragmática posteromedial derecha, con contenido adiposo.
Impresión: Signos de fracturas no desplazadas de arcos costales anteriores derechos, según lo descrito. Nódulo tiroideo izquierdo.